INFORME DE TC DE TÓRAX

HALLAZGOS:
Vía aérea principal permeable. No se observan focos de condensación ni nódulos pulmonares sospechosos. Atelectasias subsegmentarias en el lóbulo medio. No se observa derrame pleural. Tronco de la arteria pulmonar de calibre conservado. Dilatación de la aorta ascendente, hasta 47 mm. Calcificaciones parietales aórticas, con compromiso de la aorta ascendente, del arco distal y de la aorta descendente. Corazón de tamaño conservado. Prótesis valvular aórtica. Calcificaciones en arterias coronarias. Linfonodos mediastínicos de tamaño normal. Esqueleto torácico sin lesiones sustitutivas. Alambres de esternotomía continuos. Lesión focal hipodensa hepática de 29 mm, posiblemente quiste. Calcificaciones esplénicas.

IMPRESIÓN:
Dilatación de aorta ascendente. Ateromatosis cálcica aortocoronaria, con compromiso de aorta ascendente.